TC de tórax
Hallazgos: Árbol traqueobronquial principal permeable. Moderado-severo derrame pleural derecho, con componente intracisural, sin signos de tabicación con atelectasias pasivas parcial del LID, LM . Foco de condensación en el segmento anterior del LSD. Patrón de atenuación en mosaico, con disminución del calibre de los vasos en las áreas de menor atenuación. Pericardio sin alteraciones. Aumento de calibre del tronco de la atería pulmonar hasta 39 mm, con relación de diámetro tronco pulmonar/aorta mayor a 1. Aorta de calibre y trayecto normales. Ateromatosis cálcica aórtica. Corazón aumentado de tamaño. Calcificaciones coronarias. Calcificación sobreproyectada en los músculos papilares izquierdos. Linfonodos supraclaviculares izquierdos, paratraqueales superiores e inferiores bilaterales, prevasculares, retrotraqueles, para aórticos y subaórticos aumentados en número y tamaño, hasta 13 mm. Tiroides irregular, con un nódulo de 11 mm con calcificaciones excéntricas. No se observan lesiones traumáticas ni destructivas en el esqueleto toráxico.
Impresión: Extenso derrame pleural derecho con atelectasia pasiva parcial del pulmón. Signos de hipertensión pulmonar. Condensación del segmento anterior del LSD Adenopatías mediastínicas y supraclaviculares.